Informe de TC de tórax
Descripción de hallazgos: Artefacto de movimiento y respiración del paciente. Árbol traqueo-bronquial principal permeable. Pulmones adecuadamente insuflados, sin imágenes de condensación ni nódulos. Tenues opacidades lineales en los segmentos basales posteriores de ambos lóbulos inferiores y fenómenos hipoventilatorios. Superficies pleurales y pericardio sin alteraciones. Corazón de tamaño auementado Grandes vasos mediastínicos de trayecto y calibre normales. No se observan linfonodos mediastínicos aumentados de tamaño. Esqueleto torácico sin lesiones.
Impresión: Opacidales lineales periféricas basales bilaterales que pueden corresponder a fenómenos hipoventilatorios o a una incipiende enfermedad pulmonar intersticial difusa. Aumento de tamaño de cavidades cardiacas